Informe de TC de tórax
Hallazgos: Vía aérea principal permeable. Nódulo sólido de 3 mm en el segmento inferior de la língula (imagen 193). Atelectasia subsegmentaria lingular. No se observa focos de condensación. Superficies pleurales y pericardio sin alteraciones. Corazón de tamaño normal. Grandes vasos mediastínicos de trayecto y calibre normales. No se identifica linfonodos mediastínicos aumentados de tamaño. Linfonodos axilares izquierdos calcificados. Nódulo hipodenso de 5 mm en el lóbulo tiroideo derecho. Esqueleto torácico sin lesiones infiltrativas. Pequeño foco de enostosis en el cuerpo del esternón.
Impresión: Pequeño nódulo pulmonar izquierdo, de aspecto indeterminado. Nódulo tiroideo derecho.